Hallazgos: Examen técnicamente adecuado, con buena opacificación de la arteria pulmonar y sus ramas. Dudoso defecto de llene en la rama lingular. No se observan otros defectos de llene en el árbol arterial pulmonar compatibles con trombos. Tronco de la arteria pulmonar de 27 mm de diámetro. Cámaras cardiacas de tamaño conservado, con relación VD/VI < 1. Grandes vasos mediastínicos de trayecto calibre conservado. Ateromatosis calcificada aórtica y de vasos supraaórticos. Adenopatías mediastínicas paraaórtica, subaórtica, paratraqueales bajas, segmentaria y otra calcificada subcarinal de hasta de 17 mm. No se observa derrame pleural significativo. Pericardio sin alteraciones. Múltiples nódulos centrolobulillares con atenuación en vidrio esmerilado de predominio en el lóbulo inferior izquierdo, algunos de ellos con disposición en "árbol en brote", que pudiesen estar en contexto inflamatorio - Infeccioso. Se observan además otros nódulos sólidos bilaterales, el de mayor tamaño en el lóbulo superior derecho, de ubicación subpleural y que mide 9 mm, de aspecto indeterminado. Atelectasia parcial del lóbulo inferior derecho. No se observan imágenes de condensación. Cambios degenerativos de la columna dorsal.
Impresión: Dudoso defecto de llene, que puede traducir tromboembolismo pulmonar en rama lingular. Nódulos centrolobulillares en vidrio esmerilado, de predominio en el lóbulo inferior izquierdo, que pueden estar en contexto inflamatorio - Infeccioso. Nódulos sólidos bilaterales de aspecto indeterminado. Adenopatías mediastínicas, una de ellas calcificada. Considerar enfermedad por exposición crónica. Atelectasia parcial del lóbulo inferior derecho. Enfermedad ateromatosa aórtica y supra aórtica.